TC de tórax

Descripción de hallazgos:
Catéter subclavio izquierdo con extremo distal a nivel de la vena cava superior. Tráquea y bronquios principales permeables y de calibre conservado. Enfisema pulmonar centrolobulillar y paraseptal en regiòn superior de ambos pulmones e inferior del pulmón izquierdo, sin variación significativa en comparación a examen previo. Opacidades lineales de aspecto cicatricial en el lóbulo superior derecho asociada a leve dilatación bronquial, sin cambios. Pequeño nòdulo pulmonar calcificado en el segmento superior del lóbulo inferior derecho. Grandes vasos mediastínicos de calibre y trayecto conservado. Ateromatosis de aorta, arterias coronarias y de arteria subclavia izquierda, sin cambios significativos. No se identifica derrame pleural ni signos de consolidacion. No se identifican adenopatias mediastínicas ni hiliares. Corazón de tamaño normal. Gastrectomía total

Impresión:
Examen sin hallazgos sugerentes de diseminaciòn secundaria intratorácica. Enfisema pulmonar.